Tomografía computada de tórax
Descripción de hallazgos: Árbol traqueo-bronquial principal permeable. Pulmones adecuadamente insuflados, sin imágenes de condensación. Nódulo pulmonar redondeado de márgenes bien definidos, en la periféria con valores de hasta 90 UH y con área central de baja densidad en rango líquido que puede corresponder a cambios quísticos o necrosis, mide 26 x 22 mm, con una volumetría de 6 ml. Se ubica en el segmento basal lateral del lóbulo inferior izquierdo en íntima relación con el bronquio y vaso central de este segmento. No presenta calcificaciones y desplaza las estructuras adyacentes. Este nódulo no estaba presente en una radiografía del año 2009. No se observan otros nódulos pulmonares. No se identifica derrame pleural ni neumotórax. Corazón de tamaño normal, sin derrame pericárdico. Grandes vasos mediastínicos de trayecto y calibre normales. No se observan linfonodos mediastínicos, hiliares ni axilares aumentados de tamaño. Esqueleto torácico sin lesiones infiltrativas ni traumáticas.
Impresión: Nódulo pulmonar basal izquierdo, cuya naturaleza no podemos precisar y que supone una lesión neoplásica.